Informe de TC de tórax
Antecedentes clínicos: Obs bronquiectasias del lóbulo superior derecho sobreinfectada. Influenza de. Mastectomía y radioterapia. Se dispone una tomografía computada de cuello de marzo de 2019 para comparar.
Hallazgos: Tráquea: Engrosamiento de paredes bronquiales bilateral. Parénquima: Secuelas de neumonitis actínica periférica del lóbulo superior derecho y lóbulo medio. Aumento atenuación en vidrio esmerilado y condensación periférica superior derecha con broncograma aéreo que estaba presente en un examen del cuello de marzo de 2019. Opacidad nodular periférica en el lóbulo inferior derecho a 9 mm, de contorno irregular. También visible en examen previo, sin cambios. Pequeñas atelectasias posteriores mediales bilaterales. Pleura: Normal. Arteria pulmonar de calibre conservado. Aorta torácica de trayecto y calibre normal. Placas de ateroma en la pared aórtica. Corazón normal. Linfonodos hiliares y mediastínicos sin alteraciones. Esófago. Pequeña hernia hiatal. Estructura ósea: Cambios degenerativos de columna dorsal. Pared torácica: Mastectomía derecha. Calcificaciones subcutáneas. Tiroides disminuida de tamaño.
Impresión diagnóstica: Hallazgos de neumonitis actínica derecha. Signos inflamatorios bronquiales. Opacidad nodular en el lóbulo inferior derecho, inespecífica, sin variaciones.